Informe de TC de tórax

Hallazgos:
Arbol tráqueo-bronquial principal permeable. Tubo endotraqueal a 45 mm de la carina. Engrosamiento bronquial bilateral. Septos engrosados de predominio en lóbulos inferiores y derrame pleural bilateral mayor a derecha. Nódulo pulmonar en lóbulo medio de 3 mm (imagen 100) en el lóbulo superior derecho de 3,3 mm (imagen 45), de 2,8 mm (imagen 57) y 6,3 mm (imagen 74). Corazón aumentado de tamaño. Leve derrame pericárdico. Ateromatosis cálcica de arterias coronarias. Stent en la arteria coronaria derecha. Ateromatosis cálcica de vasos supraaórticos y aorta torácica, esta última presenta ateromas calcificados en el tercio distal de la aorta ascendente hacia anterior y posterior, en el arco aórtico se identifican múltiples placas de ateroma calcificadas, algunas presentan superficies irregulares al igual que la aorta descendente, el calibre de estos vasos está dentro de rangos normales. Catéter venoso central yugular derecho con extremo distal en vena cava superior. Tronco de arteria pulmonar levemente dilatado, mide 31 mm. No se observan linfonodos mediastínicos aumentados de tamaño. Esqueleto óseo sin lesiones traumáticas ni destructivas. Espondilosis dorsal. Hígado de forma, tamaño conservado, presenta disminución de la atenuación del parénquima. Dilatación de la vía biliar extrahepática hasta 12 mm sin factor obstructivo evidente por este método. Pequeña imagen nodular periférica en el tercio medio del riñón izquierdo que mide 4 mm.

Impresión diagnóstica:
Signos de edema pulmonar. Derrame pleural bilateral mayor derecha. Atelectasias basales bilaterales. Cardiomegalia. Ateromatosis de vasos supraaórticos, aórticos y coronarios su nódulo descrito. Pequeños nódulos pulmonares derechos de naturaleza indeterminada.